INFORME DE TC DE TÓRAX

HALLAZGOS:
Tráquea y bronquios permeables. Secreciones en la tráquea. Parénquima pulmonar de estructura conservada, sin focos de condensación ni nódulos sospechosos. Los pequeños nódulos descritos en estudio previo no presentan cambios. No se observa derrame pleural. Grandes vasos mediastínicos de trayecto y calibre conservado. Placas de calcio en la pared aórtica. Corazón de tamaño normal. Pericardio sin alteraciones. Linfonodos hiliares y mediastínicos de tamaño normal. No se observan lesiones óseas destructivas.

IMPRESIÓN:
Examen sin hallazgos sugerentes de diseminación secundaria en el tórax.